Tomografía computada de tórax

Hallazgos:
Se compara con examen de julio de 2019. Hallazgos. Vía aérea principal permeable. No se observa focos de condensación. Algunas densidades en vidrio esmerilado parcheadas en lóbulo inferior izquierdo. Trazas de enfisema centrolobulillar. El nódulo con broncograma aéreo del lóbulo inferior derecho descrito en examen previo ya no es visible, en su lugar sólo se observa una imagen nodular de 2 mm subpleural. No se identificó derrame pleural. Grandes vasos mediastínicos permeables. Placas de ateroma calcificadas y no calcificadas parietales aórticas. Reservorio de quimioterapia en región pectoral izquierda con extremo de catéter en vena cava superior. Corazón de tamaño normal. No se observa derrame pericárdico. No se observaron adenopatías, tampoco lesiones óseas de carácter agresivo.

Impresión:
Resolución del nódulo con broncograma aéreo del lóbulo inferior derecho, descrito en examen previo. Ateromatosis aortocoronaria.